Informe de TC de tórax
Descripción de hallazgos: Tráquea y bronquios principales permeables, secreciones mucosas en bronquio fuente derecho. No se visualiza focos de condensación. Nódulos pulmonares sólidos de 3 mm en el segmento posterior de lóbulo superior derecho (imagen 144) y uno subpleural en el segmento anterior del lóbulo superior derecho (imagen 75). Algunas opacidades nodulares subpleurales y pericisurales de morfología poligonal, que impresionan corresponder a linfonodos intrapulmonares. Leve enfisema centroacinar más confluente hacia lóbulos superiores y leve paraseptal. Bulla apical superior derecha de 25 mm. Finas bandas atelectásicas bibasales. Superficies pleurales y pericardio sin alteraciones. Grandes vasos mediastínicos de calibre normal. Placas ateromatosas cálcicas en troncos supraaórticos, aorta y arterias coronarias. No se identifican adenopatías mediastínicas ni hiliares. Corazón de tamaño normal. Esqueleto torácico sin lesiones de aspecto agresivo. Cambios degenerativos en columna dorsal. Secuelas de fracturas en arcos costales superiores derechos. Glándula tiroides con calcificaciones y nódulos hipodensos bilaterales de hasta 9 mm. Lesión hipodensa renal de 50mm y otra exofítica con densidad partes blandas de 32mm en riñón izquierdo, pequeña imagen densa cortical renal derecha de 7 mm y nódulo suprarrenal izquierdo de 19 mm (de 13 UH), no caracterizables en este estudio. Vesícula biliar no distendida, con pequeña imagen calcificada en su interior hacia el fondo, que puede corresponder a microlitiasis.
Impresión: Dos pequeños nódulos sólidos derechos, indeterminados. Moderado enfisema pulmonar. Ateromatosis cálcica aortocoronaria y del troncos supraaórticos. Nódulos y calcificaciones tiroideas.